TC DE TÓRAX
HALLAZGOS: Aorta torácica de calibre y trayecto conservados en todos sus segmentos. No se identifican flaps de disección. Placas de ateroma calcificadas marginales aorto- coronarias. Tronco de la arteria pulmonar mide 27 mm de diámetro. Corazón de tamaño normal. Leve derrame pericárdico. Leve derrame pleural bilateral, mayor a derecha. Árbol traqueobronquial principal permeable. Condensación - atelectasia del lóbulo inferior derecho. También se identifican pequeños focos de relleno alveolar peri hiliares derechos. Finas bandas atelectásicas bibasales y en el lóbulo medio. No se identifican nódulos pulmonares mayores de 5 mm. No se observan adenopatías mediastínicas. Esqueleto torácico sin lesiones óseas traumáticas ni destructivas.
IMPRESIÓN: Examen sin evidencia de disección aórtica. Condensación - Atelectasia del lóbulo inferior derecho y otros pequeños focos de relleno alveolar peri hiliares ipsilaterales que pueden estar en contexto inflamatorio infeccioso. Leve derrame pleural bilateral, mayor a derecha. Leve derrame pericárdico. Ateromatosis aortocoronaria.